Tomografía computada de tórax

Hallazgos:
Árbol traqueo-bronquial principal permeable. Los nódulos centrolobulillares, de distribución periférica en el LSD se han resuelto parcialmente y en su lugar persisten algunos focos de atenuación en vidrio esmerilado residuales. No se observan focos de condensación ni nódulos sospechosos. Superficies pleurales y pericardio sin alteraciones. Corazón de tamaño normal. Grandes vasos mediastínicos de trayecto y calibre normales. No se observan linfonodos mediastínicos aumentados de tamaño. Esqueleto torácico sin lesiones traumáticas ni destructivas. Pequeña hernia hiatal, sin signos de complicación actual.

Impresión diagnóstica:
Sin signos de diseminación de primario conocido en el tórax.